Tomografía computada de tórax

Descripción de hallazgos:
Vía aérea principal permeable, con algunas secreciones bronquiales bilaterales. Trazas de enfisema centroacinar. Atelectasia de aspecto cicatricial del lóbulo superior izquierdo, de los segmentos apical y anterior del lóbulo superior derecho y subsegmentarias de los restantes lóbulos; se asocian a bronquiectasias bilaterales predominantemente en el lóbulo superior izquierdo, de similar magnitud y distribución. Nódulos calcificados en el lóbulo inferior izquierdo, benignos, sin cambios. Corazón de tamaño normal. Ateromatosis coronaria. Grandes vasos mediastínicos de calibre normal. Ateromatosis aórtica y de vasos supraaórticos. Cambios post esofagectomía con ascenso gástrico al tórax y modificación tubular de este, sin cambios. No se identifican linfonodos mayores de 10 mm. No se observan lesiones óseas de aspecto agresivo. Clips quirúrgicos en el hemiabdomen superior.

Impresión:
Atelectasias completa del lóbulo superior izquierdo, parcial del lóbulo superior derecho y subsegmentarias de los restantes lóbulos asociadas a bronquiectasias, de aspecto cicatricial, sin cambios. Leve enfisema pulmonar. Ateromatosis aortocoronaria y de vasos supraaórticos.